Informe de TC de tórax

Hallazgos:
Aorta de calibre normal, con extensa ateromatosis parcialmente calcificada de la aorta, vasos supraaorticos y principales ramas abdominales, con placas ulceradas en abdomen, sin trombo intramural ni disección. Cambios postquirúrgicos de cirugía de revascularización coronaria. Extensa ateromatosis cálcica de arterias coronarias. Dilatación de arterias bronquiales, en especial a derecha. Vía aérea central permeable, con contenido hemático en tráquea. Extensos focos de condensación en todo los lóbulos pulmonares de predominio peribroncovascular y superior, con halo periférico de vidrio esmerilado. Engrosamiento septal liso de predominio en lóbulos inferiores a derecha. Moderada cantidad de derrame pleural bilateral, sin signos de loculación. Trazas de enfisema centroacinar. Corazón aumentado de tamaño de forma global. Calcificación del plano valvular mitral y aórtico. Adenopatías paratraqueales inferiores, posiblemente en contexto de insuficiencia cardíaca. Atrofia del riñón izquierdo. No identifico cálculos en los segmentos visibles ni hidronefrosis.

Impresión:
Extensos focos de condensación centrales, probablemente en contexto de hemorragia alveolar. Parece menos probable que corresponda a edema pulmonar. Extensa ateromatosis aórtica, de vasos supraaórticos y principales ramas abdominales, con algunas úlceras en aorta abdominal, sin signos de complicación. Cardiomegalia global con signos de congestión pulmonar Trazas de enfisema centroacinar con Signos de nefropatía crónica a izquierda.